Informe de TC de tórax

Hallazgos:
Árbol traqueo-bronquial principal permeable. Algunas secreciones en el lumen de la tráquea. No observo focos de condensación. Leve enfisema paraseptal y centrolobulillar bilateral. No observo nódulos pulmonares de aspecto sospechoso. No observo engrosamiento o derrame pleural. Corazón de tamaño normal. No observo derrame pericárdico. Vasos mediastínicos de calibre y trayecto habituales. No observo linfonodos mediastínicos o hiliares aumentados de tamaño. Esqueleto torácico sin lesiones traumáticas ni destructivas evidentes. Deformidad de la columna torácica entre los niveles T3-T6, con signos de fusión parcial de los cuerpos vertebrales, asociados a cambios degenerativos marcados a este nivel. Cálculo de 4 mm, 670 UH en el seno renal derecho.

Impresión diagnóstica:
Leve enfisema pulmonar. Deformidad y cambios degenerativos de la columna torácica. Nefrolitiasis derecha no obstructiva.